Tomografía computada de tórax

Hallazgos:
Cambios post actinicos en el lobulo superior derecho y segmento superior del lobulo inferior derecho. La imagen de excavación que se identificaba en examen previo actualmente se observa ocupada por líquido. . El bronquio lobar superior derecho se observa permeable. Imágenes de enfisema en ambos pulmones de distribución predominante en los lóbulos superiores. Adenopatía paratraqueal derecha de aproximadamente 2 cm de diámetro, sin cambios. Vena cava permeable. Discreto engrosamiento pericárdico y derrame pericárdico laminar. Cámaras cardíacas de tamaño normal. Catéter de quimioterapia con su extremo distal en vena cava superior.

Impresión:
Imágenes compatibles con secuelas de neumonitis actínica del lóbulo superior derecho y segmento superior del lóbulo inferior derecho. Adenapatia paratraqueal derecha. No se observa variaciones significativas con respecto a tomografía computada.